Antecedentes:
Control de nódulos pulmonares derechos, cáncer de colon operado, más metástasis pulmonar operada. Se compara con tomografía de noviembre de 2018.

Hallazgos:
Vía aérea principal permeable. No se observa focos de condensación. Cambios cicatriciales pleuropulmonares izquierdos. Los nódulos que se controlan en el lóbulo inferior derecho (imágenes 149 y 169) no han variado en forma ni tamaño. No han aparecido otros nódulos. Superficie pleural lisa, sin derrame. Grandes vasos mediastínicos de calibre conservado. Corazón de tamaño normal. Reservorio de quimioterapia subcutáneo pectoral derecho con extremo de catéter en aurícula derecha. No se observa adenopatías. Pequeña hernia hiatal por deslizamiento. Aumento tamaño de la tiroides a expensas del lóbulo derecho. No se observa lesiones óseas de carácter agresivo.

Impresión:
Nódulo pulmonar derecho sin cambios. Resto sin variaciones.